Informe de TC de tórax

Hallazgos:
Árbol traqueo-bronquial principal permeable. Múltiples focos parcheados de vidrio esmerilado presentes en todos los lóbulos pulmonares, de distribución preferentemente periférica, asociado a engrosamiento intersticial con patrón en crazy paving en segmentos posteriores del lóbulo inferior derecho, y en menor media en el lóbulo inferior izquierdo. Foco de condensación - atelectasia subpleural del segmento apico posterior del lóbulo superior izquierdo. No se identifican nódulos sospechosos. Nódulos calcificados bilaterales, benignos. Superficies pleurales y pericardio sin alteraciones. Corazón de tamaño normal. Grandes vasos mediastínicos de trayecto y calibre normales. Ateromatosis cálcica aórtica. No se observan linfonodos mediastínicos ni axilares aumentados de tamaño. Linfonodos mediastínicos parcialmente calcificados, Esqueleto torácico sin lesiones infiltrativas ni traumáticas. Signos de daño hepático crónico. Nefrolitiasis bilateral no obstructiva.

Impresión:
Hallazgos concordantes con neumonía por coronavirus. Ateromatosis cálcica aórtica. Signos de daño hepático crónico. Nefrolitiasis bilateral no obstructiva.